Informe de TC de tórax

Hallazgos:
Pulmones parcialmente insuflados y con artefacto de movimiento hacia las bases, limitando su interpretación. Vía aérea central principal permeable. No identifico focos de condensación. Opacidad nodular en el segmento apicoposterior del lóbulo superior izquierdo de 7 mm (imagen 89). Escasas opacidades centrolobulillares periférica, más evidentes en ápice pulmonar izquierdo y trazas de enfisema centroacinar. Nódulos pulmonares bilaterales con patrón de calcificación benigna. Pericardio fino, sin derrame. No se observa derrame pleural. Corazón de tamaño normal. Grandes vasos mediastínicos de calibre conservado. Finas placas ateromatosas calcificadas en el arco y aorta descendente. No identifico linfonodos en mediastino mayores de 10 mm. Esqueleto torácico sin lesiones agresivas evidentes.

Impresión diagnóstica:
Nódulo pulmonar izquierdo, indeterminado. Leve enfisema pulmonar. Ateromatosis aórtica.